TC de tórax
Hallazgos: La tráquea y los bronquios principales se ven permeables. Extensos focos de consolidación que comprometen el lóbulo medio y los segmentos basales de ambos lóbulos inferiores. No se observa áreas de cavitación. Enfisema pulmonar moderado de distribución centrolobulillar y predominio en lóbulos superiores. No observo neumotórax. Leve derrame pleural derecho. La aorta torácica de calibre normal, arteria pulmonar de calibre conservado. Corazón de tamaño normal. No hay derrame pericárdico. Sonda enteral por el esófago torácico con extremo distal dirigido hacia el estómago. Linfonodos mediastínicos aumentados de tamaño en ventana aorto pulmonar y subcarinales.
Impresión diagnóstica: Compatible con neumonia multilobar. Linfonodos mediastínicos posiblemente reactivos. Enfisema pulmonar. Derrame pleural laminar derecho.